Tomografía computada de tórax
Hallazgos: Árbol traqueo-bronquial principal permeable. Atelectasias bibasales subsegmentarias. No observa focos de condensación. Leve engrosamiento del intersticio axial y periférico, asociado algunas opacidades bilaterales en vidrio esmerilado. Leve derrame pleural bilateral, algo mayor a derecha. Leve derrame pericardico. Corazón de tamaño normal. Algunas placas ateromatosas calcificadas coronarias. Grandes vasos mediastínicos de trayecto y calibre normales. Adenopatías hiliares de hasta 11 mm, axilares de hasta 10 mm, paraesofágica de hasta 11 mm, y paracardiaca de hasta 15 mm. Esqueleto torácico sin lesiones traumáticas ni infiltrativas evidentes.
Impresión diagnóstica: Signos de edema pulmonar. Leve derrame pleural bilateral y leve derrame pericárdico. Adenopatías mediastínicas, hiliares y axilares. Ateromatosis coronaria.